TOMOGRAFÍA COMPUTADA DE TÓRAX
DESCRIPCIÓN DE HALLAZGOS: Árbol tráqueo-bronquial principal permeable. Engrosamiento de la pared bronquial de predominio basal bilateral. Pulmones bien insuflados sin imágenes de condensación. Enfisema centrolobulillar y paraseptal leve con dos quistes enfisematosos en el LII. Finas bandas atelectásicas basales bilaterales. No se observan nódulos mayores de 3 mm. No se observa derrame pleural. No se observan linfonodos mediastínicos aumentados de tamaño. Grandes vasos mediastínicos de trayecto y calibre normal. Corazón de tamaño normal.
IMPRESIÓN: Enfisema pulmonar. Engrosamiento de la pared bronquial posiblemente por cambios inflamatorios de la vía aérea. Nódulo pulmonar de naturaleza indeterminada.